HALLAZGOS: Árbol traqueo-bronquial principal permeable. Extensas áreas de vidrio esmerilado asociado a nodulillos centrolobulillares algunos con configuración "en árbol en brote", bilaterales de predominio axial. Atelectasia subsegmentaria en los segmentos basales. No se observa un foco de condensación ni nódulos pulmonares mayores de 4 mm Superficies pleurales y pericardio sin alteraciones. Corazón de tamaño normal. Grandes vasos mediastínicos de trayecto y calibre habituales. No se identifica linfonodos mediastínicos aumentados de tamaño. Esqueleto torácico sin lesiones infiltrativas evidentes.
IMPRESIÓN: Los cambios descritos a nivel pulmonar son inespecíficos, pero posiblemente está en un contexto inflamatorio - infeccioso. Considerar dentro de los diagnósticos diferenciales compromiso viral, germen atípico e infección por PCP. Se sugiere correlacionar con antecedentes clínicos y controlar.